TOMOGRAFÍA COMPUTADA DE TÓRAX

HALLAZGOS:
Tráquea y bronquios permeables, de calibre conservado. Parénquima pulmonar sin focos de condensación ni nódulos sospechosos. Superficies pleurales normales, sin derrame. Dilatación de aorta ascendente, mide 48 mm en la porción tubular. En la raíz aórtica mide 39 mm y aorta descendente 29 mm. Placas de calcio a la pared aórtica y arterias coronarias. Corazón de tamaño normal. No se observan linfonodos hiliares o mediastínicos aumentados de tamaño. No se observa aumento de tamaño del timo. No se definen lesiones óseas.

IMPRESIÓN DIAGNÓSTICA:
Aneurisma de aorta ascendente. Aterosclerosis aórtica y coronaria.